Informe de TC de tórax
Descripción de hallazgos: Tráquea y bronquios principales permeables. Tubo traqueal bien posicionado, la traquea aparece de mayor calibre en relacion al sitio del balon, lo que sugiere sobreinflado. Sonda enteral avanzada hacia estomago. Catéter de hemodiálisis derecho con extremo distal en vena cava superior Vía venosa central izquierda con extremo distal en vena cava superior. Prótesis vascular desde arteria subclavia derecha, cursando por pared torácica derecha. Hay gas en su lumen proximal, no evidente en estudio previo. Focos en vidrio esmerilado peribronquiales descritos en examen previo se han hecho significativamente menos evidentes. Leve derrame pleural izquierdo, con atelectasia pasiva basal ipisilateral, impresiona de menor cuantía respecto a control previo. Nódulos de 3,5 y 3 mm. en segmento apical del LSD. Nódulo calcificado de 1,3 mm el segmento lateral del LM Nódulo de 6 mm. en el segmento medial del LM. No se observa neumotórax, ni focos de consolidación. No observo derrame pericárdico. Calcificaciones aórticas y coronarias. Aplastamientos vertebrales dorsales sin variación significativa.
Impresión: Ensanchamiento traqueal en relacion a balon de TOT. Gas intraluminal en protesis vascular de pared torácica derecha. Leve derrame pleural izquierdo asociado a atelectasia pasiva ipsilateral y focos en vidrio esmerilado peribronquiales, de menor cuantía en comparación a examen previo. Nódulos pulmonares derechos, de naturaleza indeterminada.